Informe de TC de tórax

Descripción de hallazgos:
Vía aérea principal permeable. No se observa focos de condensación ni nódulos pulmonares sospechosos. No se observa derrame pleural. Superficies pleurales lisas. Grandes vasos mediastínicos de calibre normal. No se observa placas ateromatosas calcificadas en la aorta ascendente tubular. Algunas calcificaciones en el origen de los troncos supraaórticos y en la aorta descendente infradiafragmática. Corazón de tamaño normal. Extensas calcificaciones en arterias coronarias. No se observa derrame pericárdico. Linfonodos mediastínicos de tamaño normal. Esqueleto torácico sin lesiones destructivas.

Impresión:
Ateromatosis coronaria y de troncos supraaórticos.